Tomografía computada de tórax

Hallazgos:
Adecuada opacificación de la arteria pulmonar y sus ramas principales, identificando defectos de llene sugerentes de tromboembolismo pulmonar. Corazón de tamaño normal, sin signos de sobrecarga ventricular derecha. Leve derrame pericárdico. Tronco de la arteria pulmonar mide 22 8 mm. Aorta torácica de calibre normal. Vía aérea central principal permeable. No identifico focos de condensación ni nódulos sospechosos. Algunos pequeños nódulos puntiformes calcificados, benignos. Pequeñas opacidades periféricas en el aspecto posterior del segmento apical de lóbulo superior derecho. Superficies pleurales sin alteraciones. No aprecio adenopatías mediastínicas. Esqueleto torácico sin lesiones agresivas evidentes.

Impresión diagnóstica:
Estudio negativo para tromboembolismo pulmonar. Incipientes opacidades en la periferia del segmento apical de lóbulo superior derecho, que pueden de origen inflamatorio infeccioso.